INFORME DE TC DE TÓRAX
DESCRIPCIÓN DE HALLAZGOS: El tronco de la arteria pulmonar y sus ramas presenta adecuada opacificación tras la administración de medio de contraste. No se identifica defectos de llenado endoluminales en las ramas principales de la arteria pulmonar. El tronco de la arteria pulmonar mide 23 mm de diámetro. La relación ventrículo derecho - izquierdo es cercana a 1. Aorta y sus ramas de calibre conservado, permeables, con placas ateromatosas calcificadas aisladas. No se observa linfonodos mediastínicos mayores de 10 mm de diámetro. Corazón levemente aumentado de tamaño, a expensas del ventrículo izquierdo, el cual presenta hipertrofia de su pared. No se observa derrame pericárdico. Parénquima pulmonar sin alteraciones. Nodulo de 3 mm en el segmento lateral del lobulo medio. Nodulo de 3 mm en el segmento apicoposterior del lobulo superior izquierdo. No se identifica derrame pleural. Múltiples quistes hepáticos de hasta 66 mm de diámetro, ubicado este último en el lóbulo hepático izqueirdo.
IMPRESIÓN: Examen negativo para TEP. Pequeños nodulos pulmonares de naturaleza indeterminada Signos de hipertrofia ventricular izquierda. Quistes hepáticos múltiples.